INFORME DE TC DE TÓRAX
DESCRIPCIÓN DE HALLAZGOS: Nódulos pulmonares bilaterales de 5 mm. o menos, sin cambios. No se observan focos de condensación. Superficies pleurales normales. Grandes vasos y corazón sin cambios. Leve cantidad de líquido pericárdico. Linfonodos hiliares y mediastínicos de tamaño normal. Esófago moderadamente distendido con líquido en su interior. En la estructura ósea se observa esclerosis de elementos posteriores en las vértebras superiores, los que estaban presentes en estudios previos y no presenta variaciones. Se relaciona con las articulaciones interapofisiarias.
IMPRESIÓN DIAGNÓSTICA: Nódulos pulmones estables al comparar con estudios previos.